TC de tórax
Hallazgos: Árbol tráqueo-bronquial principal permeable. Grandes vasos mediastínicos de trayecto y calibre normal. Pulmones bien insuflados, sin imágenes de condensación. Banda atelectásicas y algunas bronquiectasias por tracción en hilio del lóbulo superior derecho. Banda atelectásica subsegmentaria basal en segmento posterior del LII No se observan nódulos mayores a 4 mm. No se observa derrame pleural. Pequeñas placas pleurales no calcificadas. No se observa linfonodos mediastínicos aumentados de tamaño. Algunos linfonodos paratraqueales derechos calcificados. Ateromatosis en aorta toráxico. Corazón de tamaño normal. Colelitiasis de 14 mm
Impresión: Cambios cicatriciales en el LSD con disminución de volumen y bronquiectasias por tracción. Bandas atelectásicas subsegmentaria del LII Ateromatosis aortica Colelitiasis.